Tomografía computada de tórax
Hallazgos: Árbol tráqueo-bronquial principal permeable con algunas secreciones en su lumen. Opacidades parcheadas de relleno alveolar subpleurales y peribroncovasculares en segmentos basales del lóbulo inferior derecho y lóbulo medio. No se observa derrame pleural ni neumotórax. Leve dilatación del tronco de la arteria pulmonar. Placas ateromatosas calcificadas aórticas y coronarias. Adenopatías mediastínicas paratraqueales superiores e inferiores bilaterales, mayores a derecha de hasta 18 mm. Corazón de tamaño normal. Masa renal derecha de aspecto neoplásico, sin cambios respecto a estudio previo. Acuñamiento del cuerpo vertebral de L1, sin aumento de partes blandas relacionado.
Impresión: Focos de condensación subpleurales y peribroncovasculares basales derechos y algunas en lóbulo medio. Plantean el diagnóstico diferencial entre una neumonia organizada relacionada al tratamiento y menos probablemente un compromiso neoplásico secundario. Adenopatías mediastínicas. Masa renal derecha de aspecto neoplásico. Leve dilatación del tronco de la arteria pulmonar. Ateromatosis aorto-coronaria.